Tomografía computada de tórax
Hallazgos: Aorta torácica levemente tortuosa, presenta algunas placas de ateroma cálcicas a nivel del arco aórtico y placas de ateroma blandas, destacando placa irregular en aorta descendente torácica, ubicada adyacente al nivel diafragmático, la cual se asocia a un pequeño aneurisma sacular de 25 mm de longitud, con diámetro de la aorta a este nivel de hasta 32 mm. No se observan signos de disección. Resto de medidas de la aorta son: Anillo valvular aórtico: 23 mm Porción sinusal: 37 mm Unión sino-tubular: 28 mm Aorta ascendente proximal: 31 mm Aorta ascendente distal: 33 mm Arco aórtico transverso: 21 mm Arco aórtico distal: 23 mm Istmo: 24 mm Aorta descendente: 33 mm Aorta infradiafragmática: 23 mm. Aorta a la altura del tronco celíaco: 23 mm Aorta a la altura de la arteria mesentérica superior: 24 mm. Tronco de la arteria pulmonar de 30 mm de diámetro. Corazón de tamaño normal. Placas de ateroma cálcicas en arterias coronarias. Linfonodos mediastínicos de tamaño normal. Superficies pleurales sin alteraciones. Moderada cantidad de derrame pericardico.Dos linonodos epipericardicos de hasta 8 mm. Árbol traqueo-bronquial principal permeable. Pulmones sin imágenes de condensación ni nódulos mayores de 3 mm. Leve hidroneumoperitoneo y quistes renales izquierdos visibles en cortes abdominales. Esqueleto torácico sin lesiones.
Impresión: Moderada cantidad de derrame pericárdico. Pequeño aneurisma sacular de aorta torácica descendente distal. Ateromatosis aortocoronaria. Leve hidroneumoperitoneo.Quistes renales izquierdos.